TC DE TÓRAX
DESCRIPCIÓN DE HALLAZGOS: Árbol traqueo-bronquial principal permeable. Pulmones adecuadamente insuflados, sin imágenes de condensación, derrame pleural o pneumotórax. Pequeños nódulos pulmonares calcificados menores de 3 mm en ambos lóbulos superiores, benignos. Pequeño nódulo pulmonar de 2 mm en el segmento lingular inferior. Superficies pleurales y pericardio sin alteraciones. Corazón de tamaño normal. No se observa derrame pericárdico. Grandes vasos mediastínicos de trayecto y calibre normales. No se observan linfonodos mediastínicos aumentados de tamaño. Esqueleto torácico sin lesiones.
IMPRESIÓN: Pequeño nódulo pulmonary izquierdo.